Hallazgos:
Traquea y bronquios principales permeables. En el parénquima pulmonar se observa múltiples pequeñas opacidades irregulares de distribución peribronquial distribuidas en ambos lóbulos superiores y lóbulos medios. No observo áreas de condensación ni de atenuación en vidrio esmerilado. No observo derrame pleural. En el mediastino se observa linfonodos de hasta 7 mm de ubicación paratraqueal alta, con pérdida del hilio adiposo. Adenopatías axilares bilaterales. Aorta y arteria pulmonar de calibre normal, permeables. Corazón de tamaño normal. Derrame pericárdico laminar.

Impresión:
Las tenues opacidades descritas pueden ser manifestación de proceso infeccioso, sin embargo, no se puede descartar compromiso secundario a primario conocido (paciente porta antecedentes de “sarcoma cutáneo”). Adenopatías axilares.